TC de tórax
Descripción de hallazgos: Árbol tráqueo-bronquial principal permeable. Pulmones sin imágenes de condensación ni nódulos sospechosos. Persisten las opacidades en banda y en vidrio esmerilado en las bases pulmonares, sin cambios significativos. Superficies pleurales y pericárdica sin alteraciones. Corazón de tamaño normal. Grandes vasos mediastínicos de calibre y trayecto conservado. No se observa linfonodos mediastínicos mayores de 10 mm de diámetro menor. Reservorio de quimioterapia en región pectoral izquierda, con extremo distal insinuado en vena cava superior. No se observa lesiones óseas traumáticas ni destructivas evidentes.
Impresión diagnóstica: Examen sin evidencias de diseminación intratorácica de primario conocido. Opacidades parenquimatosas basales de aspecto residual, sin cambios.